Descripción de hallazgos:
Árbol traqueo-bronquial principal permeable. Escasas secreciones en bronquios principales. Pulmones adecuadamente insuflados. Focos de condensación y atenuación en vidrio esmerilado bilaterales, de predominio peribroncovascular, en pulmón derecho y lóbulo inferior izquierdo. Nódulo de 6 mm en el segmento anterior del lóbulo superior derecho. Superficies pleurales y pericardio sin alteraciones. Corazón de tamaño normal. Grandes vasos mediastínicos de trayecto y calibre normales. Linfonodos prevertebrales e hiliares aumentados de tamaño hasta 13 mm. Imagen aérea de 13 mm adyacente a la pared lateral derecha de la tráquea toráxica superior. Esqueleto torácico sin lesiones traumáticas ni infiltrativas evidentes.

Impresión diagnóstica:
Focos de condensación y atenuación en vidrio esmerilado bilaterales, que pueden estar en el contexto de un proceso inflamatorio-infeccioso.Otra posibilidad a considerar es compromiso por S. de Kaposi. Linfonodos prevertebrales e hiliares aumentados de tamaño. Nódulo en el lóbulo superior derecho, inespecífico. Imagen aérea sugerente de traqueocele.